HALLAZGOS:
Tráquea y bronquios fuentes permeables. Divertículo traqueal posterolateral derecho. No se observa focos de condensación. Extensa masa pulmonar en el lóbulo medio hipovascular heterogénea, con áreas hipodensas, compromete prácticamente la totalidad del lóbulo, determina obstrucción completa del bronquio para dicho lóbulo y las estructuras vasculares del lóbulo medio son filiformes. La vena para el lóbulo superior derecho drena de forma independiente a la del lóbulo medio en la aurícula izquierda, sin estenosis. No se observa neumotórax ni derrame pleural. Defectos de llene y dilatación desde el origen de la rama de la arteria pulmonar para el lóbulo inferior derecho, compatibles con trombos de aspecto agudo, que se extiende a ramas segmentarias y subsegmentarias. También hay dilatación y defectos de llenado de ramas de la arteria pulmonar para los segmentos basales del lóbulo inferior izquierdo. En el origen de la rama lobar inferior derecha no se logra delimitar un plano de clivaje entre la masa pulmonar antes descrita y el contenido del lumen del vaso. Tronco de la arteria pulmonar de 24 mm de diámetro. Leve dilatación de arterias bronquiales. Cámaras cardiacas de tamaño conservado, con relación VD/VI < 1. No se observa derrame pericárdico. Impactaciones mucosas en la vía aérea distal de la língula, con atelectasias en el segmento inferior. No se observan linfonodos mediastínicos aumentados de tamaño. Hemangioma vertebral de T11 y L1. No se observa lesiones óseas en el esqueleto torácico de aspecto agresivo. Anastomosis esófago-yeyunal amplia, sin nódulos adyacentes. Nódulos tiroideos bilaterales hipodensos.

IMPRESIÓN:
Masa pulmonar del lóbulo medio de aspecto neoplásico, con las características descritas. Tromboembolismo pulmonar bilateral lobar, segmentario y subsegmentario de aspecto agudo, sin signos de sobrecarga ventricular derecha. Es posible que parte del compromiso trombótico derecho corresponda a invasión vascular tumoral. Nódulos tiroideos.